Hallazgos: Traquea y bronquios principales permeables. Persisten opacidades reticulares perifericas bilaterales, mas acentuadas en los lóbulos superiores y lóbulo medio, asociadas a bronquiectasias y bronquioloectasia por tracción y vidrio esmerilado bibasal, con mayor componente reticular que en examen previo. Se mantienen numerosos nódulos pulmonares antes descritos, de similar número y tamaño. Miden entre 3 y 5 mm, comprometiendo tanto lóbulos superiores como inferiores. No se aprecia derrame pleural. Corazón de tamaño normal. Pericardio sin alteraciones. Grandes vasos mediastínicos de calibre conservado. El tronco de la arteria pulmonar mide 22 mm. Se observa placas de ateroma calcificadas en aorta, ramas supraaórticas y arterias coronarias. Linfonodos paraaórtico aumentado de tamaño, mide 10 mm. No se identifica lesiones óseas destructivas.
Impresión: Enfermedad pulmonar intersticial difusa con elementos de fibrosis, y múltiples nódulos asociados, de patrón no consistente con UIP, con mayor compromiso que en abril de 2014. Nódulos pulmonares bilaterales, inespecíficos. Ateroesclerosis aortocoronaria.